Informe de TC de tórax

Hallazgos:
Árbol traqueo-bronquial principal permeable. Pulmones adecuadamente insuflados, sin imágenes de condensación ni nódulos. Superficies pleurales y pericardio sin alteraciones. Corazón de tamaño normal. Grandes vasos mediastínicos de trayecto y calibre normales. No se observan linfonodos mediastínicos aumentados de tamaño. Esófago cervical y torácico de calibre y trayecto normales. Esqueleto torácico sin lesiones. No se logra identificar cuerpos extraños densos en este estudio.

Impresión:
Examen sin hallazgos patológicos.Controlar según evolución.